Informe de TC de tórax

Descripción de hallazgos:
Árbol tráqueo-bronquial principal permeable. Nódulo traqueal intraluminal de 7 mm. que desaparece post tos, correspondiente a secreciones. Grandes vasos mediastínicos de trayecto y calibre normal. Calcificación parietal del arco aórtico. Diámetro del tronco de la arteria pulmonar de 20 mm. Diámetro del la aorta ascendente de 28 mm, y de la descendente de 22 mm. Pulmones poco insuflados, sin nódulos. Abundantes atelectasias bibasales parcialmente reversibles en prono. No se observa derrame pleural. No se observa linfonodos mediastínicos aumentados de tamaño, en este estudio no contrastado. Corazón de tamaño normal.

Impresión:
Atelectasias bibasales.